INFORME DE TC DE TÓRAX

HALLAZGOS:
Han disminuido los cambios inflamatorios en traquea y bronquios principales, sin embargo persiste una estenosis significativa, con estenosis subglótica de 7 mm de diámetro. Los bronquios fuentes permanecen de similar diámetro que el examen previo, aproximadamente 2,5 x 6 mm el bronquio fuente izquierdo y 3,5 x 10 mm el derecho. Los bronquios lobares se ven permeables y de calibre normal. Pulmones adecuadamente insuflados, sin imágenes de condensación ni atelectasias. En el segmento superior del lóbulo inferior izquierdo se observan las mismas imágenes nodulares calcificadas y quisticas del examen previo. Se ha hecho visible un nódulo de 6 mm en el segmento superior del lóbulo inferior derecho. Superficies pleurales sin alteraciones. No presenta derrame pleural. Leve derrame pericardico. Corazón y grandes vasos sin cambios. No se observan linfonodos mediastínicos aumentados de tamaño. Esqueleto torácico sin lesiones.

IMPRESIÓN:
Regresión completa de los focos de condensación y derrame pleural presentes en el examen previo. Mejoría de los cambios inflamatorios de la vía aérea. Persistencia de la estenosis del árbol traqueo bronquial principal con leve aumento respecto al examen previo. Imágenes secuelares en el lóbulo inferior izquierdo. Nódulo pulmonar derecho de naturaleza indeterminada.